TC de tórax
Hallazgos: Examen técnicamente adecuado, con buena opacificación de la arteria pulmonar y sus ramas. Defecto de llene central en la arteria pulmonar derecha, con extensión hacia los segmentos distales y otros defectos de llene centrales de las arterias segmentarias lingular inferior y basales posterior y lateral para el lóbulo inferior izquierdo, compatibles con trombos. Tronco de la arteria pulmonar de 31 mm de diámetro. Leve aumento de tamaño del VD, con relación VD/VI mayor 1. Restantes vasos mediastínicos de trayecto y calibre conservados. Tortuosidad de la arteria carótida derecha y aorta descendente. Calcificaciones parietales en la raíz aórtica. Foco de condensación triangular en el segmento lateral del lóbulo medio, de base pleural y densidad heterogénea. Atelectasia del segmento basal posterior del lóbulo inferior derecho y atelectasias subsegmentarias en língula y lóbulo inferior izquierdo en hemitórax. No se observa linfonodos mediastínicos aumentados de tamaño. Leve derrame pleural derecho y laminar izquierdo, pericardio sin alteraciones. Árbol traqueo-bronquial principal permeable. Leve engrosamiento de paredes bronquiales. Imágenes aisladas de enfisema centrolobulillar. No se identifica nódulos pulmonares sospechosos. Leve disminución de altura cuerpos vertebrales dorsales medios.
Impresión diagnóstica: Tromboembolismo pulmonar bilateral de aspecto reciente con algunos signos tomográficos de sobrecarga ventricular derecha. Foco de condensación del segmento lateral del lóbulo medio compatible con infarto pulmonar. Derrame pleural leve derecho y laminar izquierdo. Ateromatosis aórtica.